TC DE TÓRAX

HALLAZGOS:
Árbol tráqueo-bronquial principal permeable. No se observan imágenes de condensación. Los nódulos pulmonares sólidos descritos en examen previo de los segmentos basal posterior del lóbulo inferior derecho de 5 y 3 mm (imagen 181 y 187 respectivamente) y en el segmento basal posterior del lóbulo inferior izquierdo de 2 mm (imagen 215), mantienen similar tamaño. Han aparecido numerosos nódulos sólidos pulmonares bilaterales, predominantemente subpleurales y de distribución al azar. A modo de ejemplo, los de mayor tamaño se ubican en el lóbulo superior derecho, de 9 mm (imagen 80), segmento basal posterior del lóbulo inferior derecho de 5 mm (imagen 213), al menos tres nódulos en el lóbulo inferior izquierdo de hasta 5 mm (imagen 189, 192, 202), en língula de 4 mm (imagen 134). Grandes vasos mediastínicos de trayecto y calibre normales, permeables. El estudio contrastado muestra defectos de llene en ramas arteriales bronquiales para los segmentos basales superior, anterior y posterior del lóbulo inferior derecho, y para el segmento basal posterior del lóbulo inferior izquierdo. Corazón de tamaño normal, con relación VI//VD menor de 1. No hay derrame pleural ni pericárdico. No se identifican adenopatías mediastínicas. No se observan lesiones óseas torácicas de aspecto agresivo. Reservorio de quimioterapia en hemitórax superior derecho con catéter con extremo distal en vena cava superior.0

IMPRESIÓN DIAGNÓSTICA:
Han aparecido numerosos nódulos pulmonares bilaterales, con el aspecto de implantes secundarios. Tromboembolismo pulmonar de aspecto reciente que compromete algunas ramas segmentarias para ambos lóbulos inferiores, sin signos de sobrecarga del ventrículo derecho.